HALLAZGOS:
Árbol tráqueo-bronquial principal permeable. Grandes vasos mediastínicos de trayecto y calibre normal. Los tres nodulos del LSD han aumentado de tamaño, de 6,5 mm a 8,6 mm, de 9, 8 mm a 15,2 mm y de 12,6 mm a 19,1 mm Nódulo de 4,5 mm en el segmento superior del lobulo inferior derecho (no visible en tomografía previa). Nódulo de 4,5 mm en el segmento apicoposterior del lobulo superior izquierdo (no visible en tomografía previa). Nodulo de 5,1 mm en el segmento lateral del lobulo medio, sin variaciones significativas. No se observa derrame pleural. No se observa linfonodos mediastínicos aumentados de tamaño. Corazón de tamaño normal. Cateter de quimioterapia en vena cava superior.

IMPRESIÓN:
Aumento de tamaño de nodulos pre existentes y aparición de otros en lobulo inferior derecho y lobulo superior izquierdo.